Descripción de hallazgos:
Examen con artefacto de movimiento respiratorio, lo cual limita la interpretación. Vía aérea principal permeable. Engrosamiento bronquial difuso. Pulmones hipoinsuflados. No se observa focos de condensación ni nódulos sospechosos. Superficies pleurales y pericardio sin alteraciones. Ateromatosis calcificada y no calcificada en aorta descendente. Trombo en arteria interlobar derecha, con extensión ramas segmentarias del lóbulo inferior derecho y del lóbulo medio, de aspecto agudo. Tronco arteria pulmonar de calibre normal. Corazón de tamaño normal, no se observa derrame pericárdico. No se observa linfonodos mayores de 10 mm en el mediastino. Algunas linfonodos calcificados hiliares derechos. No se observan lesiones óseas destructivas en el esqueleto torácico.

Impresión:
Tromboembolismo pulmonar agudo lobar y segmentario derecho, sin signos de sobrecarga ventricular derecha. Ateromatosis aórtica.